TOMOGRAFÍA COMPUTADA DE TÓRAX
HALLAZGOS: Se logra adecuado contraste a nivel de arteria pulmonar y ramas segmentarias. No se observan defectos de llene sugerentes de trombos. Arteria pulmonar de calibre normal, mide 21 mm. Cámaras cardiacas de tamaño normal, con relación VD/VI menor a 1. Grandes vasos mediastínicos de trayecto y calibre normales, con algunas placas de ateroma calcificadas en aorta y arterias coronarias. Árbol tráqueo-bronquial principal permeable. Pulmones bien insuflados, sin imágenes de condensación. Nódulo calcificado de 3 mm en segmento superior del lóbulo inferior derecho, benigno. No se observa derrame pleural. No se observa linfonodos mediastínicos aumentados de tamaño.
IMPRESIÓN DIAGNÓSTICA: Examen negativo para tromboembolismo pulmonar. Sin evidencias de enfermedad neoplásica.